Tomografía computada de tórax

Descripción de hallazgos:
Persisten los signos de engrosamiento parietal difuso de la aorta toracoabdominal, que en segmento torácico compromete la aorta descendente, extendiéndose desde el istmo hacia la aorta abdominal. Este engrosamiento parietal presenta realce con el medio de contraste y mide hasta 5 mm de espesor, lo cual no ha variado significativamente en extensión ni espesor. Se han agregado la presencia de pequeñas placas hipodensas irregulares endoluminales, con una de aspecto polipoideas en el segmento torácico descendente distal, persistiendo sin mayores cambios la irregularidad parietal así como la leve dilatación (de hasta 31 mm) en los segmentos torácico alto y medio, donde actualmente se observan algunas calcificaciones parietales. No se observan flap de disección, hematomas intramurales ni cambios inflamatorios significativos del tejido adiposo peri aórtico. Restantes de la aorta torácica sin alteraciones significativas, en particular la raíz aórtica, segmento torácico ascendente y arco aórtico son de calibre normal y no muestran alteraciones parietales significativas. Las medidas aproximadas de la aorta son: - Anillo aórtico 19 x 28 mm - Porción sinusal 29 mm - Unión sinotubular 27 mm - Aorta ascendente tubular 28 mm - Arco proximal 25 mm - Arco distal 24 mm - Istmo 23 mm - Aorta torácica máximo: 31 mm a nivel del segmento torácico medio. - Aorta a nivel del diafragma de 18 mm, con lumen mínimo de 14 mm. Troncos supraaórticos de configuración habitual y calibre normal, sin alteraciones significativas de su pared. Troncos coronarios de origen habitual. Arteria pulmonar calibre normal, mide 24 mm. No se identifica defectos de llene central sugerentes de trombos. Corazón de tamaño normal. Pericardio sin alteraciones. Árbol traqueo-bronquial principal permeable. Pulmones sin imágenes de condensación ni nódulos sospechosos. No se observa derrame pleural. Linfonodos mediastínicos de tamaño conservado. Esqueleto torácico sin lesiones traumáticas ni destructivas evidentes.

Impresión:
Control de enfermedad de Takayasu con compromiso de la aorta torácica descendente y abdominal, sin cambios significativos en extensión ni calibres del segmento torácico. Leve mayor irregularidad de la superficie luminal de la aorta descendente torácica distal, con algunas placas irregulares.